Tomografía computada de tórax

Hallazgos:
Traquea y bronquios principales permeables. Campos pulmonares bien expandidos . consolidaciones en ambos lobulos inferiores. Leve derrame pleural bilateral. Ateromatosis aortica. Corazón de tamaño normal. No hay derrame pericardio .

Impresión:
Consolidaciones en ambos lobulos inferiores. Leve derrame pleural bilateral. Ateromatosis aortica.